Hallazgos: Se logra adecuado contraste de la arteria pulmonar y sus ramas principales. No se identifica defecto de llene sugerente de trombos. El tronco de la arteria pulmonar es de calibre normal, mide 20 mm. Corazón aumentado de tamaño, con una relación ventrículo derecho/ventrículo izquierdo mayor a 1. Grandes vasos mediastínicos de trayecto y calibre conservados, con placas de ateroma calcificadas en aorta, tronco supraaórtico y arterias coronarias. No se identifican linfonodos mediastínicos aumentados de tamaño. Bandas atelectásicas en lóbulo inferior derecho y atelectasia parcial del segmento basal posterior del lóbulo inferior izquierdo. No se observa neumotórax. Hernia hiatal por deslizamiento. Nódulos hipodensos en ambos lóbulos tiroideos, el mayor de aproximadamente 5 mm. Severa escoliosis dorsal de convexidad a derecha. Dilatación de la vía biliar extra hepática, mide hasta 11 mm a nivel del colédoco.
Impresión: Examen negativo para tromboembolismo pulmonar. Hernia hiatal por deslizamiento. Ateromatosis cálcica de aorta, tronco supraaórtico y arterias coronarias. Bocio multinodular. Dilatación de la vía biliar extrahepática. Severa escoliosis dorsal.